Informe de TC de tórax

Hallazgos:
Artefacto de movimiento respiratorio, lo que limita la calidad del estudio. Adecuado contraste a nivel de arteria pulmonar y sus ramas. No se observan defectos de llene sugerentes de trombos. Arteria pulmonar a nivel de la bifurcación de calibre normal. Cámaras cardiacas de tamaño normal, sin desviación de septo y con relación VD/VI menor a 1. Aorta de trayecto y calibre normales. Vía aérea principal permeable. Pulmones sin focos de condensación ni nódulos sospechosos. No se observa derrame pleural. No se observa linfonodos mediastínicos aumentados de tamaño.

Impresión:
Examen sin evidencias de tromboembolismo pulmonar.